Tomografía computada de tórax

Descripción de hallazgos:
Árbol traqueo-bronquial principal permeable. No se observan focos de condensación ni nódulos sospechosos. Opacidades posteriores y bandas subsegmentarias bibasales y en LM de aspecto atelectásico. Superficies pleurales y pericardio sin alteraciones. Corazón de tamaño normal, con adecuada congruencia ventrículo auricular. Arco aórtico a derecha con emergencia de vasos supraaórticos de proximal craneal en el siguiente orden: carótida común izquierda, carótida común derecha, subclavia derecha y arteria subclavia izquierda. Esta última emerge posterior al esófago desde una pequeña dilatación diverticular de la aorta (divertículo de Kommerell) y es de fino calibre en su origen con un diámetro mínimo de 3 mm. No asocia persistencia del ligamento arterioso ni dilatación de arterias mamarias internas. Primera intercostal superior izquierda de leve mayor calibre, mide aproximadamente 4 mm. No se observan linfonodos mayores a 10 mm. Esqueleto torácico sin lesiones de aspecto agresivo.

Impresión:
Arco aórtico derecho con arteria subclavia izquierda aberrante.